Hallazgos: Vía aérea principal permeable. No se observa focos de condensación. Persiste pequeño nódulo subpleural de 3 mm. en el segmento lateral del lóbulo medio, sin cambios. No han aparecido nuevos nódulos. No se observa derrame pleural. Reservorio de quimioterapia pectoral izquierdo, con catéter con extremo distal en la vena yugular interna ipsilateral, la cual no tiene representación tras la inyección del medio de contraste en este estudio, hallazgo presente en examen previo. Restantes vasos mediastínicos permeables y de calibre conservado. Corazón de tamaño normal. Leve dilatación de la raíz de la aorta, mide 41 mm. Linfonodos mediastínicos normales. Esqueleto torácico sin lesiones destructivas.
Impresión: Pequeño nódulo pulmonar derecho estable en tamaño. Resto del examen sin cambios significativos.